Tomografía computada de tórax

Hallazgos:
Árbol traqueo-bronquial principal permeable. No se observa imágenes de condensación ni nódulos sospechosos. Nódulo sólido de 4 mm adyacente a la cisura mayor derecha y otro de 3 mm en la cisura mayor izquierda, ambos con características de linfonodos intrapulmonares. Enfisema pulmonar de predominio paraseptal leve - moderado en lóbulos superiores, con algunas bulas apicales. Superficies pleurales y pericardio sin alteraciones. Corazón de tamaño normal. Grandes vasos mediastínicos de trayecto y calibre normales. Mínima ateromatosis coronaria. Timo aumentado de tamaño con signos de degeneración adiposa avanzada. No se observa adenopatías mediastínicas. Lesión de aspecto trabeculado en el cuerpo vertebral de T4, con borde esclerótico y que no compromete cortical, mide 9 mm en eje mayor.

Impresión diagnóstica:
Enfisema pulmonar leve - moderado. Ateromatosis coronaria.